HALLAZGOS: Examen técnicamente suficiente, con buena opacificación y sus ramas principales. No se observa defecto de llenado sugerente de trombos. Tronco de la arteria pulmonar mide 25 mm. Corazón de tamaño normal. Relación ventricular conservada. No se observa derrame pericárdico. Grandes vasos mediastínicos de trayecto y calibre normales. No se observa adenopatías mediastínicas. Vía aérea central permeable. No se observan focos de condensación, opacidades en vidrio esmerilado ni nódulos sospechosos. Superficies pleurales sin alteraciones. Cambios postquirúrgicos de by-pass gástrico. Dilatación de la vía biliar extrahepática mide hasta 12 mm en el hepático común. No se observa lesiones óseas de aspecto agresivo.
IMPRESIÓN DIAGNÓSTICA: Sin evidencia de tromboembolismo pulmonar ni neumonía. Dilatación de la vía biliar extrahepática sin factor obstructivo evidente por este método.